Informe de TC de tórax
Hallazgos: Examen limitado por artefacto de movimiento respiratorio. Árbol traqueo-bronquial principal permeable. No se observa focos de condensación ni nódulos. Escasas bandas atelectásicas en lóbulos inferiores. Superficies pleurales y pericárdica sin alteraciones. Corazón de tamaño conservado. Grandes vasos mediastínicos de trayecto y calibre normal. No se observan linfonodos aumentados de tamaño. Esqueleto torácico sin lesiones de aspecto agresivo. Focos escleróticos costales y vertebrales, con aspecto de focos de enostosis.
Impresión diagnóstica: Examen sin evidencia de diseminación al tórax.